Descripción de hallazgos:
Vía aérea central permeable. Leve engrosamiento de las paredes bronquiales de predominio en lóbulos superiores. Nódulo subsólido de 4 mm en segmento apical del LSI (imagen 95). Pequeños nódulos sólidos de 5 y 3 mm en el segmento anterior del LSD (imágenes 158 y 159 respectivamente). Leve enfisema paraseptal y trazas de centroacinar. No se observa condensaciones. Superficies pleurales y pericardio sin alteraciones. Corazón de tamaño normal. Calcificaciones coronarias. Grandes vasos mediastínicos de tamaño y calibre normal. Placa de ateroma mixta en arco aórtico. No se observa adenopatías mediastínicas. Aumento de tamaño de la tiroides, con pequeños nódulos hipodensos bilaterales, y leve extensión al mediastino. Lesión geográfica y trabeculada del cuerpo vertebral de T5, sugerente de hemangioma. No se observa lesiones óseas destructivas. Cambios degenerativos multisegmentarios de la columna cervical y dorsal.

Impresión:
Pequeños nódulos pulmonares sólidos derechos, de naturaleza indeterminada. Dado antecedente se sugiere controlar con TC en 6-12 meses. Leve engrosamiento de las paredes bronquiales y nódulo subsólido en LSD sugerente de enfermedad de la vía aérea pequeña. Considerar bronquiolitis asociada al hábito tabáquico en resolución. Leve enfisema pulmonar. Ateromatosis aorto-coronaria. Bocio tiroideo parcialmente intratorácico, que se sugiere estudiar con ecotomografía tiroidea. Hemangioma del cuerpo vertebral T5.